HALLAZGOS: Se identifica una masa de partes blandas hiliar central izquierda con compromiso hiliar que realza al contraste. comprime la rama principal izquierda de la arteria pulmonar y amputa el bronquio para el LSI, determinando una atelectasia lobar completa. Múltiples nódulos pulmonares bilaterales de distintos tamaños, el mayor de 13 mm. Múltiples adenopatías confluentes paraaórticas, subaórticas, hiliares bilaterales paratraqueales superiores e inferiores, subcarinales, retrocrurales, de hasta 19 mm de diámetro. Enfisema paraseptal y centrolobulillar en las regiones superiores. Superficies pleurales y pericardio sin alteraciones. Corazón de tamaño normal. No se identifican lesiones óseas traumáticas ni destructivas Como hallazgo incidental se identifican múltiples lesiones hipovasculares hepáticas, sugerentes de implantes secundarios.
IMPRESIÓN: Masa hiliar izquierda con características de neoplasia. Atelectasia secundaria completa del LSI. Adenopatías mediastínicas e hiliares bilaterales. Nódulos pulmonares y lesiones hepáticas de aspecto secundario.